Hallazgos:
Árbol tráqueo-bronquial principal permeable. Grandes vasos mediastínicos de trayecto y calibre normal. Como variante anatómica, la arteria carótida común izquierda se origina a nivel del tronco braquiocefálico derecho. Dilatación del tronco de la arteria pulmonar hasta 3.5 cm.. Dos vías venosas centrales una a nivel de la vena cava superior y la otra en aurícula derecha. Pulmones hipoinsuflados. Condensación atelectásica a nivel de ambos lóbulos inferiores y lóbulo medio. Derrame pleural a izquierda, de escasa cuantía. No se observa linfonodos mediastínicos aumentados de tamaño. Corazón de tamaño no evaluable, sin derrame pericárdico.

Impresión diagnóstica:
Dilatación arteria pulmonar Derrame pleural izquierdo y condensaciones pulmonares bibasales